Informe de TC de tórax
Hallazgos: Traquea y bronquios pricipales permeables, de calibre conservado. Pulmones adecuadamente insuflados. No se observan nodulos mayores de 3 mm ni focos de condensacion. Vasos mediastinicos de calibre conservado. No se observan linfonodos mediastinicos, hiliares ni parietales aumentados de tamaño. Timo de aspecto normal para la edad. Corazon de tamaño normal. No se observa derrame pelural ni pericárdico. Estructura osea sin hallazgos significativos. Linfonodos axilares prominentes.
Impresión diagnóstica: Examen sin hallazgos significativos.